TC de tórax

Hallazgos:
Examen limitado por artefactos de movimiento y pulmones hipoinsuflados. Árbol traqueo-bronquial principal permeable, con secreciones traqueobronquiales. El bronquio izquierdo parece con lumen filiforme, prácticamente colapsado. No se observan imágenes de condensación ni nódulos sospechosos. Atelectasia de segmentos basales del lóbulo inferior izquierdo. Resolución de las atelectasias subsegmentarias basales derechas. Enfisema pulmonar moderado. No se observa derrame pleural ni neumotórax. Corazón de tamaño normal. No se observa derrame pericárdico. Dos imágenes ovaladas bien delimitadas en el mediastino prevascular, sin cambios. Ateromatosis cálcica aórtica y de troncos supraaórticos. Prótesis aórtica metálica que se extiende desde el arco, distal a la emergencia de la arteria carótida común izquierda y previo al origen de la arteria subclavia izquierda, hasta el tercio medio de la aorta descendente torácica. No se observan colecciones periaórticas. Puente protésico entre arteria subclavia izquierda y carótida común ipsilateral. Persiste de similar tamaño la colección hemática visualizada en la profundidad del músculo pectoral mayor izquierdo (actualmente de 60-65 UH y 40x33 mm), asociada a similar aumento de la densidad del tejido adiposo de la región axilar izquierda. No se observan linfonodos mediastínicos ni axilares aumentados de tamaño. Sonda enteral con extremo infradiafragmático. Esqueleto torácico sin lesiones infiltrativas. Fracturas recientes de los arcos costales anteriores 2do al 6to a derecha y 4to y 5to a izquierda, las derechas levemente desplazadas. Puente óseo entre 1er y 2do arcos costales izquierdos. Nódulo tiroideo derecho de 15 mm.

Impresión diagnóstica:
Broncomalacia del bronquio principal izquierdo. Atelectasia basal izquierda, sin cambios significativos. Moderado enfisema pulmonar bilateral. Hematoma pectoral izquierdo, de menor densidad y similar tamaño. Fracturas costales. Resto del estudio sin variaciones significativas.